Tomografía computada de tórax

Hallazgos:
Árbol traqueo-bronquial principal permeable. Pulmones hipoinsuflados, sin imágenes de condensación ni nódulos sospechosos. Atelectasia de segmentos basales del lóbulo inferior izquierdo y subsegmentarias basales derechas. Enfisema pulmonar paraseptal sustancial y moderado centrolobulillar. No se observa derrame pleural ni neumotórax. Corazón de tamaño normal. No se observa derrame pericárdico. Dos imágenes ovaladas con densidad líquida en el mediastino prevascular, en contacto con el pericardio, bien delimitadas, sin alteraciones del tejido adiposo adyacente, de 42 x 21 mm y de 41 x 35 mm, que no han variado respecto a Angiotac del 5 de mayo de 2020. Ateromatosis cálcica aórtica y de troncos supraaórticos. Prótesis aórtica metálica que se extiende desde el arco, distal a la emergencia de la arteria carótida común izquierda y previo a la arteria subclavia izquierda, ocluyendo esta última, hasta el tercio medio de la aorta descendente torácica. No se observan colecciones periaórticas. Puente protésico entre arteria subclavia izquierda y arteria carótida común ipsilateral. Aumento de la densidad del tejido adiposo de la región axilar izquierda, observándose en la profundidad del músculo pectoral mayor y adyacente a la arteria subclavia, una colección hemática (80 UH) de 30 x 34 mm. No se observan linfonodos mediastínicos ni axilares aumentados de tamaño. Sonda enteral con extremo infradiafragmático. Esqueleto torácico sin lesiones infiltrativas. Fracturas recientes de los arcos costales anteriores 2do al 6to a derecha y 4to y 5to a izquierda, las derechas levemente desplazadas. Puente óseo entre primer y segundo arco costales izquierdos. Nódulo tiroideo derecho de 15 mm. Pequeños divertículos en colon descendente, sin signos de complicación.

Impresión diagnóstica:
Atelectasias bibasales mayores a izquierda. Moderado enfisema pulmonar. Pequeño hematoma en la profundidad del músculo pectoral mayor izquierdo. Fracturas recientes de arcos costales anteriores bilaterales. Nódulo tiroideo derecho. Dos lesiones quísticas en el mediastino anterior, sin cambios.